HALLAZGOS: Tráquea y bronquios principales permeables. No se observa imágenes de condensación. Se observa aumento de tamaño de varios de los nódulos sólidos informados en el estudio previo; particularmente de aquellos de mayor tamaño. Por ejemplo, en la reconstrucción coronal: - Nódulo en lóbulo superior derecho de 16 mm aumentó a 18 mm - Nódulo en língula de 29 mm aumentó a 39 mm - Nódulo paracisural derecho de 18 mm aumentó a 26 mm. Varios nódulos pequeños (menores a 3 mm) han aumentado de tamaño sobre 6 mm. El nódulo lingular se asocia a compresión de las estructuras broncovasculares y atelectasia parcial del parénquima distal. Engrosamiento de septos interlobulillares en la región basal del lóbulo inferior derecho que puede estar dado por bloqueo o invasión linfática. No se observa derrame pleural. Corazón de tamaño conservado. Pericardio sin alteraciones. Grandes vasos mediastínicos de calibre y trayecto normal. Adenopatías hiliares y mediastínicas de mayor tamaño en estudio anterior p.ej. La adenopatía hiliar derecha que medía 14 mm, mide 23 mm y adenopatía paraesofágica que medía 11 mm, mide 19 mm. Además han aumentado de tamaño adenopatías paratraqueal, subcarinal e hiliares izquierdas. No se observa lesiones óseas traumáticas ni destructivas. Reservorio de quimioterapia en región pectoral derecha con extremo distal en aurícula derecha. Stent en vena cava inferior
IMPRESIÓN DIAGNÓSTICA: Nódulos pulmonares bilaterales de mayor tamaño, compatibles con crecimiento de implantes metastásicos Aumento de tamaño de adenopatías hiliares y mediastínicas.